TC de tórax

Descripción de hallazgos:
Árbol traqueo-bronquial principal permeable. No se observa focos de condensación ni nódulos pulmonares de aspecto sospechoso. Nódulo sólido subpleural y parcialmente calcificado de 3 mm en el segmento basal posterior del lóbulo inferior derecho (imagen 223), inespecífico. Superficies pleurales y pericardio sin alteraciones. Corazón de tamaño normal. Tronco de la arteria pulmonar de 33 mm, con relación arteria pulmonar / aorta mayor de 1. Leve dilatación de una arteria bronquial, que mide hasta 2 mm. El resto de los grandes vasos mediastínicos son de trayecto y calibre normales. No se observan linfonodos mediastínicos, hiliares ni axilares aumentados de tamaño. Pequeño linfonodo paracardíaco de 4 mm, inespecífico Esqueleto torácico sin lesiones traumáticas ni infiltrativas evidentes. Ausencia del lóbulo tiroideo izquierdo.

Impresión diagnóstica:
Dilatación del tronco de la arteria pulmonar, que puede reflejar hipertensión pulmonar.